Descripción de hallazgos: La arteria pulmonar y sus ramas presentan adecuada opacificación tras la administración de medio de contraste. No se observa defectos de llenado endoluminales en forma bilateral. El tronco de la arteria pulmonar mide 23 mm de diámetro. La relación ventrículo derecho-izquierdo es menor a 1. Corazón aumentado de tamaño. Leve cantidad de derrame pericárdico. Linfonodos paraesofagicos superiores aumentados de tamaño. Aorta y grandes vasos permeables. Nodulos pulmonares bilaterales de distintos tamaños, algunos de contornos bien definidos y otros irregulares. Tambien se observa focos de condensación con broncograma aereo en ambos pulmones. En los lóbulos inferiores se observa condensación adyacente a los derrames, posiblemente por atelectasia pasiva. Derrame pleural bilateral de moderada cuantía. Cánula de traqueostomía ubicada a 22 mm de la carina. Nodulos tiroideos bilaterales.
Impresión: Examen negativo para TEP. Los nódulos pulmonares bilaterales pueden corresponder a compromiso metastásico o émbolos sépticos. Adenopatias mediastinicas. Derrame pleural moderado bilateral. Leve derrame pericárdico.